HALLAZGOS: Los nódulos pulmonares visualizados en estudio previo de Julio del 2010 han aumentado de tamaño y han aparecido nuevos nódulos. Un nódulo que se ubicaba en el segmento apical del lóbulo superior derecho adyacente a la traquea que medía 11 mm. actualmente mide 2,5 cm., el nódulo ubicado en el segmento anterior del lóbulos superior derecho que medía 11 mm. actualmente mide 2,1 cm. y una pequeña imagen nodular adyacente a la vena cava que medía 1,3 cm. actualmente mide 2,3 cm. La mayoría de las lesiones del hemitórax derecho contactan la superficie pleural y han aparecido también engrosamientos nodulares en la pleura. No se observan focos de condensación ni signo de compromiso intersticial. Grandes vasos de configuración y calibre conservado. Adenopatía mediastínica para esofágica de 2 cm. Aumento de tamaño de linfonodos subcarinal e hiliar derecho.
IMPRESIÓN: Ca de recto con metástasis pulmonares. Signo de progresión de las lesiones visualizadas en estudio previo y aparición de nuevos nódulos. Adenopatías mediastínicas.